Tomografía computada de tórax

Hallazgos:
Árbol tráqueo-bronquial principal permeable. Grandes vasos mediastínicos de trayecto y calibre normal. Pulmones bien insuflados. Persisten las opacidades bilaterales en vidrio esmerilado de distribución broncocéntrica, perihiliar y central, que han aumentado levemente de cuantía, haciéndose algo más confluentes. No se observa derrame pleural. No se observa linfonodos mediastínicos aumentados de tamaño. Corazón de tamaño normal. La arteria pulmonar principal mide 29 mm. La aorta ascendente mide 33 mm y la descendente 24 mm

Impresión:
Control de hemorragia alveolar, de leve mayor cuantía que en control previo.